Informe de TC de tórax
Hallazgos: Examen técnicamente adecuado, con buena opacificación de la arteria pulmonar y sus ramas. No se observa defectos de llene compatibles con trombos. Tronco de la arteria pulmonar de calibre normal, mide 26 mm de diámetro. Cámaras cardiacas de tamaño conservado, con relación VD/VI < 1. No se observan linfonodos mediastínicos aumentados de tamaño. Superficies pleurales y pericardio sin alteraciones. Árbol traqueo-bronquial principal permeable. Focos de atenuación en vidrio esmerilado redondeados de distribución peribroncovascular y periférica de similar extensión respecto a estudio previo. Se han hecho evidentes nuevos focos tenues y pequeños de similares características en segmentos superior del lóbulo inferior izquierdo, posterior del lóbulo superior derecho, apicoposterior del lóbulo superior izquierdo y en segmentos basales del lóbulo inferior derecho. Han disminuido de tamaño y densidad las condensaciones periféricas del lóbulo superior izquierdo pero h aparecido un foco condensación peribroncovascular en el segmento apicoposterior (imagen 147). Esqueleto torácico sin lesiones.
Impresión: Examen sin evidencias de tromboembolismo pulmonar. Leve mayor extensión del compromiso pulmonar respecto al estudio previo.